TC de tórax

Antecedentes:
Sepsis de foco respiratorio. Obs TEP. Neoplasia lóbulo superior derecho. Se dispone de examen del 25-5-19 para comparar.

Descripción de hallazgos:
Examen técnicamente adecuado, con adecuada opacificación en arteria pulmonar y sus ramas. Numerosos defectos de llene centrales que determinan dilatación vascular, compatibles con trombos de aspecto agudo y que comprometen la rama intermedia derecha extendiéndose hacia el lóbulo inferior derecho sus segmentos basales lateral y posterior. A izquierda se observa compromiso de las ramas basal anteromedial y basal lateral del lóbulo inferior. Aumento significativo del derrame pericárdico, siendo actualmente severo, con un espesor de hasta 39 mm y que limita la evaluación de la relación de las cavidades ventriculares. Trombo intracavitario en aurícula izquierda. Trombosis de la vena cava superior que se extiende hacia la confluencia cavo atrial. Trombosis parcial del segmento distal de la vena yugular derecha que se extiende hacia la confluencia con la vena subclavia y luego por toda la extensión de la vena cava superior. También existe trombosis del tronco venoso braquiocefálico y de la vena yugular izquierda. La extensa masa pulmonar centrada en el lóbulo superior derecho de 10 x 8,3 y 10 cm en sus ejes transversos principales y cefalocaudal respectivamente, muestra extenso compromiso de las estructuras broncovasculares lobares derechas, determinando infiltración y marcada estenosis de la rama principal derecha, amputación de las ramas para el lóbulo superior y de la vena pulmonar superior derecha. Contacta ampliamente la pleura parietal y mediastínica y parte la aorta ascendente, infiltra y estenosa el bronquio fuente derecho y luego amputa los bronquios para el lóbulo superior. Hacia la región apical se observa destrucción de la pared torácica, con infiltración y destrucción de la primera y segunda costilla, extendiéndose hacia el espacio supraclavicular. Tronco de la arteria pulmonar de 26 mm de diámetro. Aorta torácica de calibre conservado, con placas ateromatosas mixtas, algunas de superficie irregular del arco y aorta descendente. Troncos supraaórticos permeables, con placas ateromatosas mixtas. El derrame pleural bilateral con densidad líquida, siendo moderado a derecha y leve a izquierda. En particular a derecha ha aumentado significativamente. Campo pulmonar derecho casi completamente atelectasiado, persistiendo parcialmente insuflados el lóbulo medio y el segmentos anterior del lóbulo inferior. Atelectasias subsegmentarias a izquierda. Adenopatías mediastínicas paratraqueales bilaterales, subaórticas, subcarinales e hiliares bilaterales. También se identifican algunas adenopatías axilares derechas y algunas pequeñas en cadenas mamarias internas de hasta 6 mm

Impresión:
Tromboembolismo pulmonar agudo central derecho y bilateral de vasos segmentarios. Severo derrame pericárdico, que ha aumentado respecto a estudio previo. Trombos intracavitarios en AD y AI, posiblemente trombo tumoral. Gran masa pulmonar en lóbulo superior derecho con extenso compromiso de las estructuras broncovasculares y de la pared torácica. Derrame pleural bilateral, con aumento significativo a derecha, siendo actualmente moderado. Asocia compromiso atelectásico del campo pulmonar izquierdo. Ateromatosis aortocoronaria y de vasos supraaórticos, con placas irregulares aórticas. Trombosis de las venas yugulares, tronco venoso braquiocefálico y de la vena cava superior hasta la confluencia con la aurícula derecha.